Descripción de hallazgos:
Vía aérea principal permeable. Cisura accesoria de la língula como variante anatómica. No se observan focos de condensación ni nódulos sospechosos. Pequeños nódulos calcificados basales aislados, benignos. Pequeño nódulo en vidrio esmerilado adyacente a la cisura menor derecha de 4 mm (imagen 141). Trazas de enfisema centroacinar. Discreto engrosamiento pleuro-parenquimatoso apical bilateral. Superficies pleurales y pericardio sin alteraciones. Corazón de tamaño normal. Pequeña calcificación epipericárdica izquierda de 5 mm. Arteria subclavia derecha aberrante con trayecto retro esofágico, como variante anatómica. Grandes vasos mediastínicos de calibre normal. No se observa adenopatías mediastínicas. Tampoco hay evidencia de lesiones óseas de aspecto agresivo.

Impresión:
Leve enfisema pulmonar. Pequeño nódulo en vidrio esmerilado aislado derecho de aspecto benigno, sin indicación de seguimiento.